INFORME DE TC DE TÓRAX

HALLAZGOS:
Vía aérea central principal permeable. No se aprecian imágenes de condensación ni nódulos pulmonares de aspecto sospechoso. Trazas de enfisema pulmonar centroacinar. Corazón de tamaño normal. Pericardio fino, sin derrame. Superficies pleurales sin alteraciones. Grandes vasos mediastínicos de calibre y trayecto normales. No identifico adenopatías mediastínicas. Esqueleto torácico sin lesiones agresivas evidentes.

IMPRESIÓN:
Trazas de enfisema pulmonar centroacinar.